TOMOGRAFÍA COMPUTADA DE TÓRAX

DESCRIPCIÓN DE HALLAZGOS:
Árbol traqueo-bronquial principal permeable. Secreciones traqueales. Pulmones hipoinsuflados. Vidrio esmerilado difuso de predominio en posición gravitatoria, posiblemente por fenómeno hipoventilatorio. Opacidades nodulares basales izquierdas (4) de hasta 10 mm. No se observa imágenes de condensación. A derecha se observa derrame pleural de moderada cuantía con engrosamiento pleural liso e imágenes nodulares pleurales, una en el LSD en su aspecto apical de hasta 9 x 10 mm, otra en la pleura mediastínico de 11 x 25 mm y yuxtadiafragmático de 20 x 14 x 10 mm. Corazón de tamaño normal. Aorta y arteria pulmonar de calibre normal. Escasas placas parietales parcialmente calcificadas. No se observa adenopatías mediastínicas. Esqueleto torácico sin lesiones traumáticas ni infiltrativas evidentes. Elevación del hemidiafragma izquierdo. Válvula de derivación ventriculoperitoneal.

IMPRESIÓN:
Moderado derrame pleural derecho asociado a engrosamientos nodulares que plantean la posibilidad de una enfermedad neoplásica. Nódulos pulmonares izquierdos, de naturaleza indeterminada. Leve ateromatosis aortica. Se sugiere considerar estudio histológico.